Informe de TC de tórax

Descripción de hallazgos:
Examen limitado por artefacto de movimiento del paciente. Se observan defectos de llene en el tronco de la arteria pulmonar derecha y en todas sus ramas segmentarias y en la rama para el segmento inferior de la arteria pulmonar izquierda, compatibles con trombos cronicos y areas de recanalizacion hacia ramas del lóbulo superior derecho. Además, se identifican defectos de llene en las ramas del lóbulo inferior derecho con características agudas. Tronco de la arteria pulmonar de 33 mm de diámetro. Cámaras cardiacas de tamaño conservado, con relación VD/VI mayor a 1. La aorta ascendente mide 34 mm y la descendente mide 27 mm. No se observan linfonodos mediastínicos aumentados de tamaño. Derrame pleural bilateral, mayor a derecha. Pericardio sin alteraciones. Árbol traqueo-bronquial principal permeable. Pulmones poco insuflados, sin imágenes categoricas de condensación. Esqueleto torácico sin lesiones.

Impresión:
Signos de Tromboembolismo pulmonar de aspecto cronico en algunas zonas como del tronco de la arteria pulmonar derecha y ramas segmetarias superiores y lóbulo medio y de la rama para el segmento inferior izquierdo, asociado a dilatación del tronco de la arteria pulmonar. Además, se identifican trombos en el lóbulo inferior derecho con características agudas. Signos de de hipertensión pulmonar y sobrecarga ventricular derecha. Derrame pleural bilateral, mayor a derecha.